Tomografía computada de tórax

Hallazgos:
Examen con artefacto de movimiento, lo cual degrada la calidad. Se obtiene buena opacificación de la arteria pulmonar y sus ramas. No se observan defectos de llene endovasculares en el árbol arterial pulmonar compatibles con trombos. Tronco de la arteria pulmonar de 23 mm de diámetro. Relación VD/VI < 1. Ambos valores en rango normal. Grandes vasos mediastínicos sin alteraciones. Leve aumento de tamaño de linfonodos paraaórticos y subcarinales. Corazón de tamaño normal. Pericardio sin alteraciones. Leve derrame pleural izquierdo. Árbol traqueo-bronquial principal permeable. Condensación atelectásica basal izquierda. Llama la atención un área hipondensa en el espesor de la condensación, sin embargo no se reconoce un trombo evidente en arteria relacionada. Atelectasia subsegmentaria basal derecha posterior. Esqueleto torácico sin lesiones.

Impresión:
Examen sin evidentes trombos en la circulación pulmonar. Condensación atelectásica en ambos lóbulos inferiores con área hipodensa en el espesor de la condensación a izquierda. Leve derrame pleural izquierdo. Se sugiere considerar evaluación con doppler venoso de extremidades inferiores.